Tomografía computada de tórax

Hallazgos:
Árbol tráqueo-bronquial principal permeable. Grandes vasos mediastínicos de trayecto y calibre normal. Nódulo de 2 mm en el segmento basal posterior del lobulo inferior izquierdo, sin variaciones. Nódulo de 3 mm en el segmento apicoposterior del lobulo superior izquierdo, sin variaciones. No se observa derrame pleural. No se observa linfonodos mediastínicos aumentados de tamaño. Corazón de tamaño normal.

Impresión diagnóstica:
Pequeños nódulos pulmonares de naturaleza indeterminada, estables en tamaño.